DESCRIPCIÓN DE HALLAZGOS: Traquea y bronquios permeables y de calibre normal. Tubo traqueal bien situado. Ascenso del hemidiafragma derecho. Condensación y disminución de volumen del lóbulo inferior derecho. Leve condensación periférica basal izquierda. No se observa derrame pleural. Grandes vasos de configuración y calibre conservado. Corazón de tamaño normal. Leve derrame pericárdico. Linfonodos mediastínicos sin alteración. Sonda enteral avanzada hacia el abdomen.
IMPRESIÓN: Ascenso del hemidiafragma derecho Atelectasia pasiva del lóbulo inferior derecho. Leve derrame pericárdico.